TC de tórax
Descripción de hallazgos: Tráquea y bronquios principales permeables. No se identifican imágenes de condensación. Pequeño nódulo pulmonar de 3 mm en segmento basal posterior del lóbulo inferior izquierdo (imagen 235), inespecífico. Pequeña imagen sugerente de impactación mucosa de la vía aérea distal del segmento basal posterior de lóbulo inferior izquierdo. Superficies pleurales y pericardio sin alteraciones. Grandes vasos mediastínicos de calibre y trayecto conservados. Corazón de tamaño normal. No se identifican adenopatías mediastínicas. Tejido tímico en mediastino anterior. Esqueleto torácico sin lesiones de aspecto infiltrativo ni destructivas evidentes.
Impresión: Imágenes de impactación mucosa de la vía aérea distal.